Tomografía computada de tórax

Hallazgos:
Vía aérea principal permeable. Pulmones poco insuflados, con leve ascenso de la cúpula frénica izquierda. No se aprecian focos de condensación ni nódulos mayores de 5mm. Quistes aéreos aislados, pudieran ser de origen enfisematoso. Derrame pleural bilateral leve, sin signos de loculación y mayor a izquierda. Se asocia engrosamiento de los septos y atelectasias subsegmentarias bibasales. Pericardio sin derrame. Grandes vasos mediastínicos de calibre normal. Placas ateromatosas calcificadas en aorta, algunos troncos supra-aórticos y más extensas en vasos coronarios. Tronco de la arteria pulmonar de 28mm. Escasas burbujas de gas retroesternales y adyacentes a la vena cava superior, tronco arterioso y vasos carotideos. Leve enfisema de las partes blandas cervicales bajas y en pared torácica bilateral. Corazón de tamaño conservado. Linfonodos del mediastino menores de 10mm, con algunos calcificados paratraqueales inferiores e hiliares derechos. Esófago torácico con sonda enteral avanzada al abdomen. Adyacente al muñón duodenal se observa una colección hidroaérea de 21 x 39 mm en los ejes axiales, no identificando extravasación evidente con el uso de contraste endoluminal. Dos drenajes abdominales con extremos distales algo ascendidos al tórax, adyacentes a la anastomosis esófago yeyunal. Esqueleto torácico sin lesiones agresivas evidentes.

Impresión diagnóstica:
Leve neumomediastino y enfisema de partes blandas de la pared torácica y cervical baja. Colección hidroaérea adyacente al muñón duodenal. Derrame pleural bilateral leve, mayor a izquierda. Leve ascenso de la cúpula diafragmática izquierda con atelectasias subsegmentarias basales. Ateromatosis aortocoronaria y de vasos supra aórticos.